Antecedentes: Obs. Derrame Hallazgos Examen limitado por artefacto de movimiento respiratorio. Árbol traqueo bronquial principal permeable. No se observan imágenes de condensación. Nódulo sólido subpleural de 8 mm (imagen 189) en segmento basal lateral del lóbulo inferior derecho, posiblemente linfonodo intrapulmonar. No se identifica nódulos de carácter sospechoso. Derrame pleural laminar bilateral, mayor a derecha. Corazón de tamaño normal, mínima cantidad de líquido pericárdico Calcificaciones coronarias. Grandes vasos mediastínicos de calibre y trayecto conservados. Placas de ateroma calcificadas y no calcificadas aórticas y en troncos supraaórticos. No observo linfonodos hiliares ni mediastínicos aumentados de tamaño. Fractura consolidada del sexto arco costal posterior derecho. No se observan lesiones óseas de carácter agresivo.

Impresión:
Derrame pleural laminar bilateral, mayor a derecha. Ateromatosis aortocoronaria y de troncos supraaórticos.